INFORME DE TC DE TÓRAX

HALLAZGOS:
Árbol tráqueo-bronquial principal de calibre normal. Quistes enfisematosos bilaterales. No se observan imágenes de condensación ni nódulos mayores de 3 mm. Opacidades en vidrio esmerilado subpleurales dorsales del lóbulo inferior derecho, posiblemente por hipoinsuflación. Atelectasias subsegmentarias de ambas bases pulmonares. No se observa derrame pleural. No se observa linfonodos mediastínicos aumentados de tamaño. Grandes vasos mediastínicos de trayecto y calibre normal. Placas de ateroma de la aorta y de los troncos arteriales supraaórticos, algunas de ellas calcificadas. Finas calcificaciones de las arterias coronarias. Corazón de tamaño normal. Derrame pericárdico de moderada cuantía, sin engrosamientos visibles. Nódulo sólido del lóbulo del lóbulo tiroideo izquierdo, mide 11 mm y presenta calcificaciones periféricas.

IMPRESIÓN:
Sin hallazgos sugerentes de enfermedad neoplásica. Derrame pericárdico moderado. Enfisema pulmonar leve. Ateromatosis cálcica aórtica, de los troncos arteriales supraaórticos y de las arterias coronarias. Nódulo tiroídeo izquierdo.